Hallazgos: Se logra adecuado contraste a nivel de arteria pulmonar y sus ramas segmentarias. No se identifican defectos de llene endoluminales compatibles con trombos. Arteria pulmonar de calibre normal, mide hasta 26 mm de diámetro maximo. La relación ventrículo derecho - ventrículo izquierdo es menor a 1 y no se observa desviación del tabique interventricular hacia la izquierda. Aorta torácica, troncos arteriales supra aórticos y arteria pulmonar de calibre normales y permeables. Gruesas calcificaciones parietales aórticas de predominio en cayado. No se evidencian signos de disección aórtica. Corazón de tamaño normal, sin derrame pericardico. Árbol tráqueo-bronquial principal de calibre normal y permeable. Pulmones bien insuflados, sin condensación ni nódulos. No hay derrame pleural ni neumotórax. No se observa linfonodos mediastínicos mayores a 10 mm. Hígado de forma y tamaño normal, sin lesiones focales evidentes. Dilatación de la vía biliar intra y extrahepática, que alcanza los 10 mm en el hepático común. No se identifica la vesícula biliar. Clips quirúrgicos en lecho vesicular. Riñones bien situados, de forma y tamaño normales, concentran adecuadamente el medio de contraste, sin signos de hidronefrosis ni litiasis. En riñon izquierdo se identifica lesión redondeada, de 53 UH, que mide 14 mm, que no realza tras la administración de contraste. Páncreas de forma normal, con mayor tamaño a lo esperado para la edad de la paciente, con adecuado realce con el medio de contraste, hay aumento de la atenuación del tejido adiposo peripancreático y líquido retroperitoneal y en ambas goteras parietocólicas. Pequeña imagen nodular de 5mm en el proceso uncinado del páncreas, de aspecto quístico. Venas suprahepàticas, porta y esplénica permeables. Bazo de forma y tamaño normal, con bazo accesorio de 21 mm. Glándulas suprarrenales sin alteraciones. Estómago poco distendido. Asas intestinales y colon de calibre conservado. Divertículos de colon, no complicados.
Impresión: Examen negativo para tromboembolismo pulmonar y disección aórtica actual. Signos de pancreatitis aguda. Pequeña imagen de aspecto quístico en el proceso uncinado, de 5mm. Leve dilatación de la vía biliar intra y extrahepática. Diverticulosis de colon, no complicada. Quiste renal denso a izquierda. Extensa ateromatosis aórtica.